Hallazgos: En el segmento posterior del lóbulo superior derecho persiste un nódulo mixto de 2.3 cm, con una porción central sólida, con broncograma aéreo que mide 8 mm y una porción periférica en “vidrio esmerilado”, la lesión contacta la pleura la cual se observa levemente retraida a este nivel. Persisten también cuatro pequeños nódulos no calcificados del segmento superior del lóbulo inferior derecho, sin variaciones respecto a examen previo. Pequeñas densidades nodulares de 2 mm en lóbulo inferior izquierdo (2), sin cambios respecto a examen previo. Atelectasias planas en ambos lóbulos inferiores, de similar aspecto que en examen previo. Engrosamiento pleural con pequeñas calcificaciones en el ápice pulmonar izquierdo, asociado a una banda fibrosa en el parénquima adyacente, sin variación. Aorta y arteria pulmonar de calibre normal, calcificaciones parietales aórticas. Corazón de tamaño normal. No observo derrame pericárdico. Fracturas costales consolidades a derecha.
Impresión: Nódulo mixto del lóbulo superior derecho, persistente respecto a examen previo, plantea como primera posibilidad diagnóstica una neoplasia de lento crecimiento, se sugiere correlación histológica. Varios nódulos pulmonares de aspecto indeterminado, estables. Secuela pleuroparenquimatosa del LSD.